Hallazgos:
Vía aérea principal permeable. No se observa condensaciones ni nódulos de carácter sospechoso. Banda atelectásica basal izquierda. Pequeños engrosamientos pleuroparenquimatosos apicales bilaterales, inespecíficos. No se observa derrame pleural. Grandes vasos mediastínicos permeables. Corazón de tamaño normal. Calcificaciones coronarias. No se observa derrame pericárdico. Nódulos tiroideos. No se identificaron adenopatías. Prótesis mamarias bilaterales. No se identifica lesiones óseas de carácter agresivo.

Impresión:
Ateromatosis coronaria. Nódulos tiroideos.